HALLAZGOS: Árbol traqueo-bronquial principal permeable. Nódulos calcificados bilaterales de aspecto no sospechoso. Opacidades reticulares periféricas, principalmente localizadas en lóbulos inferiores, lóbulo medio y língula, asociadas a bronquiolectasias por tracción, sin cambios significativos respecto al examen anterior. Mosaico de perfusión de predominio en lóbulos inferiores. Superficies pleurales con material de sutura. No se observa derrame pleural. Corazón de tamaño conservado, pericardio sin alteraciones. Dispositivo de marcapasos con electrodos aurícula y ventrículo derecho. Aorta de trayecto y tamaño sin alteraciones. Placas aterotamosas en arco aórtico y segmento intraabdominal. Tronco de arteria pulmonar de calibre normal. No se observan linfonodos mediastínicos mayores aumentados de tamaño. Esqueleto torácico con cambios degenerativos. Fracturas antiguas costales derechas.
IMPRESIÓN: Enfermedad pulmonar intersticial fibrosa (neumonitis por hipersensibilidad crónica), sin cambios significativos